Hallazgos: Arbol tráqueo bronquial principal permeable. No se identifican imágenes de condensación. El nódulo del segmento superior del lóbulo inferior izquierdo ha disminuido de tamaño de 4 a 2 mm (imagen 74). No han aparecido nuevos nódulos. Bandas densas basales izquierdas compatibles con fenómenos atelectásicos subsegmentarios. Corazón de tamaño conservado. Grandes vasos mediastínicos de trayecto y calibre conservado. El tronco de la arteria pulmonar mide 25 mm y la aorta ascendente mide 36 mm. No se observa linfonodos mediastínicos aumentados de tamaño. No se observan lesiones óseas destructivas en este examen. Reservorio subcutáneo pectoral derecho con catéter con extremo en vena cava superior.
Impresión: Disminución de tamaño del nódulo del LII.